Tomografía computada de tórax
Hallazgos: Vía aérea principal permeable, algunas secreciones en el lumen de la tráquea. Leve engrosamiento bronquial difuso y algunas bronquiectasias cilíndricas aisladas en los lóbulos inferiores. No se observa focos de condensación. Leve enfisema pulmonar paraseptal. Densidades nodulares pequeñas escasas y en vidrio esmerilado periféricas en los lóbulos inferiores, algo mayores a derecha. No se observa derrame pleural. Nódulos subpleurales poligonal bilaterales que pueden corresponder a linfonodos. Grandes vasos mediastínicos de calibre normal, calcificaciones parietales aórticas. Corazón de tamaño conservado. No se observa derrame pericárdico. Calcificaciones coronarias. No se identificaron adenopatías. Sin lesiones óseas de carácter agresivo.
Impresión diagnóstica: Densidades en vidrio esmerilado subpleurales bibasales, inespecíficas, pudieran reflejar proceso inflamatorio en evolución. Leve enfisema pulmonar. Ateromatosis aortocoronaria.